INFORME DE TC DE TÓRAX
HALLAZGOS: Árbol traqueo-bronquial principal permeable. Ascenso diafragmático derecho, que determina significativa atelectasia del lóbulo inferior derecho y el lóbulo medio, identificándose leve dilatación de los bronquios del lóbulo medio, lóbulo inferior derecho, língula y lóbulo inferior izquierdo. Foco de condensación en el segmento anterior del lóbulo inferior izquierdo. No se identifican nódulos pulmonares sospechosos mayores de 6 mm. Superficies pleurales y pericardio sin alteraciones. Corazón de tamaño normal. Disminución de calibre de tronco braquicefálico derecho y vena cava supeiror, con formación de algunas colaterales. Resto de los grandes vasos mediastínicos de trayecto y calibre normales. Ateromatosis aórtica. tronco bovino como variante anatómica. No se observan linfonodos mediastínicos aumentados de tamaño. Esqueleto torácico sin lesiones infiltrativas evidentes. En el cuerpo vertebral de T11 se identifica imagen sugerente de hemangioma. Imagen hipodensa en el lóbulo tiroideo izquierdo de 15 mm.
IMPRESIÓN: Foco de condensación en el lóbulo inferior izquierdo. Ascenso diafragmático derecho que determina atelectasias en el LM y LID. Estenosis significativa de tronco braquicefálico derecho y vena cava superior, de aspecto crónico. Signos de bronquiectasias pulmonares.